Hallazgos: Estudio con adecuado contraste de la arteria pulmonar y sus ramas principales pero subóptima opacificación de las ramas distales, en este contexto no se observan defectos de llene compatibles con trombos. Tronco de la arteria pulmonar de calibre normal. Cámaras cardiacas de tamaño conservado, con relación VD/VI < 1. Aorta permeable y de calibre normal. Han aparecido adenopatías en región paratraqueal inferior derecha, subcarinal y subaórtica, de hasta 15 mm. Superficies pleurales y pericardio sin alteraciones. Árbol traqueo-bronquial principal permeable. Aparición de nuevos focos de vidrio esmerilado y aumento de tamaño y densidad del compromiso alveolar panlobar conocido, con mayor compromiso de los lóbulos inferiores, predominando el "empedrado" y las condensaciones. Esqueleto torácico sin lesiones.
Impresión: Examen sin evidencias de tromboembolismo pulmonar. Progresión de la neumonía multifocal. Adenopatías mediastínicas.